HALLAZGOS: Árbol traqueo-bronquial principal permeable. Pulmones adecuadamente insuflados, sin imágenes de condensación ni nódulos sospechosos. Superficies pleurales y pericardio sin alteraciones. No se identifica derrame pleural ni neumotórax. Corazón de tamaño normal. Aorta y arteria pulmonar de calibre normal. No se observa adenopatías mediastínicas. Esqueleto torácico sin lesiones traumáticas ni infiltrativas evidentes. Mínimo enfisema subcutáneo en el tercio distal y medial a la región escapular izquierda. Disminución de la densidad hepática. Contenido denso intravesicular visualizado parcialmente.
IMPRESIÓN: Mínimo enfisema subcutáneo medial a la región escapular izquierda. Esteatosis hepática difusa. Contenido denso vesicular, posiblemente colelitiasis.